Tomografía computada de tórax

Hallazgos:
Leve artefacto de movimiento respiratorio. Adecuado contraste de arteria pulmonar y ramas principales. No se observan defectos de llene sugerentes de trombos. Arteria pulmonar de calibre normal. Cámaras cardiacas de tamaño normal, sin desviación de septo y con relación VD/VI menor a 1. Calcificaciones en arterias coronarias. Grandes vasos mediastínicos de trayecto y calibre normales. Placas de ateroma, algunas calcificadas, en pared aórtica y de vasos arteriales supraaórticos. Árbol tráqueo-bronquial principal permeable, con una imagen nodular parietal traqueal inferior izquierda, posiblemente secreciones. . Pulmones sin imágenes de condensación ni nódulos sospechosos. Atelectasias subsegmentarias bibasales. No se observa derrame pleural. No se observa linfonodos mediastínicos aumentados de tamaño. Linfonodo subcarinal calcificado. Pequeña hernia diafragmática posterior derecha con contenido adiposo.

Impresión diagnóstica:
Examen sin evidencia de tromboembolismo pulmonar. Ateromatosis aórtica, coronaria y de los vasos supraaórticos.